TOMOGRAFÍA COMPUTADA DE TÓRAX
HALLAZGOS: Tronco de la arteria pulmonar adecuadamente contrastado y permeable, mide 29 mm de diámetro. No se observan defecto de llene sugerentes de tromboembolismo hasta las ramas arteriales segmentarias. Corazón discretamente aumentado de tamaño. La relación ventrículo derecho/izquierdo es menor a 1. No se observan trombos intracavitarios. Calcificación de la válvula mitral. El árbol bronquial izquierdo se observa completamente ocupado por secreciones desde el bronquio fuente hacia distal, lo que se asocia a atelectasia y condensación global del pulmón izquierdo. Extenso derrame pleural bilateral. Grandes vasos mediastínicos de trayecto y calibre normal. Ateromatosis aórtica. No se observa linfonodos mediastínicos aumentados de tamaño.
IMPRESIÓN DIAGNÓSTICA: Examen negativo para TEP. Atelectasia y condensación global pulmonar izquierda. Extenso derrame pleural bilateral.